TC de tórax

Hallazgos:
Árbol traqueo-bronquial principal permeable. Cambios cicatriciales postquirúrgicos apicales sin cambios significativos. Los nódulos pulmonares bilaterales han aumentado de tamaño, a modo ejemplo, la masa pulmonar basal derecha que en el estudio previo medía 37 mm actualmente mide 38 mm (imagen 223) y la masa de la periferia de la língula que anteriormente medía 33 mm actualmente mide 35mm. (Imagen 129). No se observa derrame pleural. Corazón de tamaño normal. Pericardio sin alteraciones. Grandes vasos mediastínicos de calibre y trayecto conservados. No se identifica linfonodos mediastínicos aumentados de tamaño. Pequeños linfonodos paracardíacos derechos, sin variaciones. No se identifica lesiones óseas infiltrativas ni destructivas. Reservorio de quimioterapia pectoral izquierdo con catéter con extremo distal en aurícula derecha.

Impresión diagnóstica:
Metástasis pulmonares de mayor tamaño respecto a estudio previo